Informe de TC de tórax

Hallazgos:
Vía aérea principal permeable. Ascenso del hemidiafragma derecho. Persisten sin variaciones significativas los elementos de fibrosis descritos en exámenes previos. No se observa panalización. Ha aparecido un foco de vidrio esmerilado peribroncovascular en el segmento anterior del lóbulo superior izquierdo. No se observa derrame pleural. Aorta torácica de calibre conservado, con placas de ateroma calcificadas parietales y en troncos supraaórticos. Tronco de la arteria pulmonar mide 30 mm. Corazón de tamaño normal. Finas calcificaciones en el plano valvular mitral y calcificaciones en arterias coronarias. Algunos linfonodos mediastínicos levemente aumentados de tamaño, sin cambios.

Impresión diagnóstica:
Control de enfermedad pulmonar difusa fibrosa, estable respecto a 2013. Foco de vidrio esmerilado en el lóbulo superior izquierdo de reciente aparición, que puede corresponder a un proceso agudo sobreagregado o a progresión de la enfermedad. Ateromatosis cálcica aórtica, de troncos supraaórticos y arterias coronarias.